Tomografía computada de tórax

Hallazgos:
Árbol traqueo-bronquial principal permeable. Pulmones adecuadamente insuflados, no se observa imágenes de condensación. Enfisema pulmonar de predominio centrolobulillar mayor en las regiones medias y superiores. Nódulo de 5 mm en segmento apical del LSD (imagen 63), nódulo de 4 mm en segmento medial del lóbulo medio (imagen 212) y nódulo de 10 mm en LID (imagen 202). Nódulo de 3 mm basal izquierdo (imagen 242). En nódulo de mayor tamaño y el basal izquierdo eran visibles en un estudio de abdomen del año 2015. Banda atelectásica en la língula. Superficies pleurales y pericardio sin alteraciones. Corazón de tamaño normal. Grandes vasos mediastínicos de trayecto y calibre normales. Ateromatosis aortica y coronaria. No se observan linfonodos mediastínicos aumentados de tamaño. Fracturas costales izquierdas antiguas.

Impresión:
Nódulos pulmonares inespecíficos. El de mayor tamaño a derecha y el basal izquierdo estaban presentes en un estudio anterior y no presentan cambios. Enfisema pulmonar. Ateromatosis aortocoronaria.